Informe de TC de tórax

Descripción de hallazgos:
Árbol tráqueo-bronquial principal permeable. No se observa imágenes de condensación. Nódulo sólido de 5 mm en el segmento apicoposterior de lóbulo superior izquierdo (imagen 38) y un nódulo en vidrio esmerilado de 6 mm en el segmento anterior del mismo lóbulo (imagen 84). Nódulo subpleural de 4 mm en el segmento lateral del lóbulo medio (imagen 177), con aspecto de linfonodo intrapulmonar. Trazas de enfisema centrilobulillar. Atelectasias subsegmentarias bibasales. Superficie pleural y pericardio sin alteraciones. Dilatación de la aorta ascendente hasta 45 mm. Corazón de tamaño normal. Calcificaciones en arterias coronarias. No se observa adenopatías hiliares, mediastínicas ni axilares. No se observa lesiones óseas traumáticas ni destructivas. Pequeños nódulos hipodensos tiroideos.

Impresión:
Pequeños nódulos pulmonares izquierdos, de naturaleza indeterminada. Dilatación de aorta ascendente. Ateromatosis coronaria. Nódulos tiroideos. Mínimo enfisema pulmonar.